TC de tórax
Hallazgos: Examen técnicamente adecuado, con buena opacificación de la arteria pulmonar y sus ramas. No se observan defectos de llene en el árbol arterial pulmonar compatibles con trombos. Tronco de la arteria pulmonar de 27 mm de diámetro. Cámaras cardiacas de tamaño conservado, con relación VD/VI < 1. Grandes vasos mediastínicos sin alteraciones. Superficies pleurales y pericardio sin alteraciones. Linfonodo paracardiaco derecho, de 6 mm de diámetro menor. No se observan linfonodos mediastínicos aumentados de tamaño. Árbol traqueo-bronquial principal permeable. Pulmones adecuadamente insuflados, sin imágenes de condensación ni nódulos. Esqueleto torácico sin lesiones.
Impresión: Examen sin evidencias de tromboembolismo pulmonar.